TC DE TÓRAX

DESCRIPCIÓN DE HALLAZGOS:
Se logra adecuado contraste a nivel de arteria pulmonar y ramas segmentarias. Se observa defecto de llene que ocupa parte del lumen de la arteria de los segmentos basales del lóbulo inferior izquierdo y lingular, sugerentes de trombos. Arteria pulmonar a nivel de la bifurcación de calibre aumentado, mide 32 mm. Cámaras cardiacas de tamaño normal, sin desviación de septo y con relación VD/VI menor a 1. Se observa tubo endotraqueal a 3 cm de la carina, apoyado en la pared derecha de la traquea. Árbol tráqueo-bronquial principal permeable. Pulmones hipoinsuflados, con numerosos focos de condensación bilaterales, de menor tamaño, asociados a bronquiectasias y pequeñas cavitaciones, en no visualizadas en estudio anterior. Bandas atelectásicas en los lóbulos inferiores. Mínimo derrame pleural bilateral, mayor a izquierda, menor que en examen previo. No se observa linfonodos mediastínicos aumentados de tamaño. Catéter venoso yugular derecho, con su extremo inferior en aurícula derecha. Sonda enteral con extremo distal en ángulo de Treitz.

IMPRESIÓN:
Tromboembolismo pulmonar sin signos de sobrecarga del VD. Neumonia multifocal con pequeñas áreas de cavitación en su espesor, se sugiere descartar TBC. Bronquiectasias en los segmentos ya descritos, no visualizadas previamente Mínimo derrame pleural bilateral, de menor cuantía que en estudio previo Aumento de calibre de tronco de la arteria pulmonar, compatible con hipertensión pulmonar.